Tomografía computada de tórax
Descripción de hallazgos: Tráquea y bronquios principales permeables, de calibre conservado. Áreas de vidrio esmerilado peribroncovascular en segmentos basal lateral y posterior del LID y en segmento superior del LII. Nódulo sólido de 3 mm en segmento basal posterior del LID. Linfonodos mediastínicos levemente aumentados de tamaño, con adenopatía paratraqueal derecha de 10 mm de diámetro menor. Adenopatías axilares de hasta 10 mm. Vasos mediastínicos de calibre conservado. La arteria pulmonar mide 22 mm, la aorta ascendente 27 mm y la descendente 25 mm. Calcificaciones en arterias coronarias. Corazón de tamaño normal. Pleura y pericardio sin alteraciones. Estructura ósea sin hallazgos significativos. Linfonodos del ligamento gastrohepático y periportales levemente aumentados de tamaño, hasta 9 mm de diámetro menor. Quiste renal derecho de 15 mm.
Impresión: Densidades en vidrio esmerilado bilaterales, probablemente de origen inflamatorio- infeccioso. Nódulo pulmonar en LID de naturaleza indeterminada. Adenopatías mediastínicas y axilares. Ateromatosis cálcica de arterias coronarias. Linfonodos del ligamento gastrohepático y periportal aumentados de tamaño.